Hallazgos: Tráquea y bronquios principales permeables, con abundantes secreciones. Divertículo traqueal posterolateral derecho. Bronquiectasias cilíndricas y varicosas en todos los lóbulos pulmonares, predominando en el lóbulo inferior izquierdo. Ha disminuido de tamaño el foco condensación cavitado del lóbulo superior derecho, sí como el compromiso del lóbulo medio pero ha aparecido neumotórax loculado anterosuperior a derecha. También han disminuido el foco de condensación lingular y el foco del segmento basal anteromedial del lóbulo inferior izquierdo. Estos focos se acompañan de leve aumento de densidad del tejido adiposo extrapleural adyacente pero no muestran compromiso de la pared torácica. Ha aparecido una opacidad nodular peribroncovascular de aproximadamente 11 mm en el segmento superior del lóbulo inferior derecho. La opacidad focal peribroncovascular del lóbulo superior izquierdo en el segmento anterior no muestra cambios significativos (imagen 126). También han aparecido algunos focos de vidrio esmerilado subpleurales en el segmento basal posterior del lóbulo inferior derecho. Moderado enfisema pulmonar centroacinar. Derrame pleural izquierdo moderado, con engrosamiento y realce difuso de la pleura y burbujas de gas. Grandes vasos mediastínicos permeables y de calibre normal. Placas de ateroma parcialmente calcificadas parietales aórticas y en troncos supraaórticos. Corazón de tamaño normal, no se observa derrame pericárdico. Calcificaciones coronarias y en el anillo mitral. Linfonodos mediastínicos paratraqueales superiores derechos e inferiores bilaterales e hiliares de hasta 15 mm. Esqueleto torácico sin lesiones infiltrativas. Calcificaciones en las partes blandas adyacentes a la glenoides derecha.
Impresión: Disminución de tamaño de los focos de condensación cavitados bilaterales. Derrame pleural izquierdo moderado, con caracteres de exudado. Neumotórax derecho loculado. Aparición de opacidad pulmonar focal y de pequeños focos de vidrio esmerilado en el lóbulo inferior derecho inespecíficos. Adenopatías mediastínicas e hiliares. Enfisema pulmonar. Bronquiectasias bilaterales. Ateromatosis aortocoronaria.